Informe de TC de tórax

Hallazgos:
Árbol traqueo-bronquial principal permeable. No se identifica imágenes de condensación. Nódulo peribronquiolar de 4 mm en el segmento apical del LSD (imagen 80), sin cambios. No se aprecia nuevos nódulos. Quiste aéreo de 14 mm en el lóbulo superior derecho, sin cambios. Superficies pleurales y pericardio sin alteraciones. Corazón de tamaño algo aumentado. Tronco de la arteria pulmonar de 27 mm. Dilatación de la aorta descendente porción proximal, mide 41 mm, sin cambios significativos. Mínima ateromatosis aórtica y en el origen de los troncos supraaórticos. Dispositivo de cierre de ductus. No se observa linfonodos mediastínicos aumentados de tamaño. Esqueleto torácico sin lesiones traumáticas ni infiltrativas evidentes.

Impresión:
Pequeño nódulo pulmonar derecho, sin variaciones. Resto del estudio sin cambios.